Tomografía computada de tórax
Hallazgos: Árbol traqueo-bronquial principal permeable. Se aprecia áreas de vidrio esmerilado de distribución parcheada pulmonares bilaterales, constituyendo un patrón en mosaico, de predominio en las bases, sin evidencia de dilatación o engrosamiento de bronquios, disminución de la trama vascular ni significativo atrapamiento aéreo en cortes en espiración. Este patrón ya estaba presente en cortes de tórax de tomografía de abdomen y pelvis de 2015. Tenue retículo subpleural en el lóbulo medio, inespecífico. No se identifica imágenes de condensación ni nódulos mayores de 4 mm. Superficies pleurales y pericardio sin alteraciones. Corazón de tamaño normal. Grandes vasos mediastínicos de trayecto y calibre normales. En particular, el tronco de la arteria pulmonar de calibre que es normal, mide 20 mm No se observa linfonodos mediastínicos aumentados de tamaño. Esqueleto torácico sin lesiones traumáticas ni infiltrativas evidentes. Disminución difusa de la densidad hepática, compatible con esteatosis.
Impresión: Patrón de atenuación en mosaico pulmonar bilateral, inespecífico.